Informe de TC de tórax

Descripción de hallazgos:
Grandes vasos mediastínicos de calibre conservado. Corazón de tamaño normal. No se observa adenopatías mediastínicas. Tráquea y bronquios principales permeables. No se observa derrame pericárdico ni pleural. No se observan focos de condensación ni neumotórax. Pequeñas bandas hipoventilatorias basales izquierdas. Nódulo pulmonar de 4 mm en el segmento superior del lóbulo inferior derecho, de naturaleza indeterminada. Fractura del arco posterior de la novena y décima costillas izquierdas, no desplazadas.

Impresión:
Fracturas del arco posterior de la novena y décima costilla izquierda. Pequeño nódulo pulmonar derecho de naturaleza indeteminada.